Informe de TC de tórax
Hallazgos: Cáncer de endometrio IV, sospecha de tromboembolismo pulmonar. Hallazgos. Contraste adecuado de la arteria pulmonar y sus ramas, que no se identifica defectos de llenado que sugieran trombos. El tronco de la arteria pulmonar mide 27 mm, de calibre conservado. Corazón de tamaño normal, con aumento de grosor de las paredes del VI, no se observa derrame pericárdico. Calcificaciones coronarias y en la pared de la aorta. Aorta torácica permeable de calibre normal. No se observaron adenopatías. Vía aérea principal permeable. Foco condensación hipodenso periférico en el segmento basal posterior del lóbulo inferior derecho, con una calcificación puntiforme central y algunos márgenes algo nodulares, que estaba presente en tomografía del abdomen del 22 de septiembre y que ha aumentado de tamaño. Nódulo pulmonar sólido de 8 mm en el segmento anterior del lóbulo superior derecho (112). Otros nodulillos pequeños no mayores de tres milímetros bilaterales. Bandas atelectásicas bibasales. Sin lesiones óseas de carácter agresivo.
Impresión: Sin evidencia tromboembolismo pulmonar. Foco condensación basal derecho de mayor tamaño que en examen previo, pudiera corresponder a una lesión neoplásica. Nódulo pulmonar de lóbulo superior derecho de naturaleza indeterminada. Ateromatosis aortocoronaria. Hipertrofia ventricular izquierda.